TC de tórax
Descripción de hallazgos: Árbol tráqueo-bronquial principal permeable, disminución del diámetro coronal de la traquea (en vaina de sable). Grandes vasos mediastínicos de trayecto y calibre normal. El tronco de la arteria pulmonar mide 28 mm, la aorta ascendente 37 mm y la descendente 29 mm. Pulmones bien insuflados, sin imágenes de condensación ni nódulos mayores a 2 mm. Enfisema moderado, de predominio centrilobulillar en ambos campos pulmonares. No se observa derrame pleural ni pericardico.. No se observa linfonodos mediastínicos aumentados de tamaño. Corazón de tamaño normal. Ateromatosis calcificada del arco aortico. Esqueleto óseo torácico sin alteraciones. Las imágenes del abdomen superior muestran acentuada esteatosis hepatica.
Impresión: Enfisema paraseptal y centrilobulillar bilateral. Ateromatosis calcificada del arco aortico. Esteatosis hepatica.